TC DE TÓRAX

HALLAZGOS:
Árbol traqueo- bronquial principal permeable. No se observa imágenes de condensación ni nódulos sospechosos. Superficies pleurales y pericardio sin alteraciones. Corazón de tamaño normal. Ateromatosis cálcica de arterias coronarias. Grandes vasos mediastínicos de trayecto y calibre normales. No se observan adenopatías mediastínicas. Esqueleto torácico sin lesiones traumáticas ni destructivas.

IMPRESIÓN:
Examen sin evidencia de diseminación torácica de primario conocido. Ateromatosis cálcica de arterias coronarias.